Informe de TC de tórax

Hallazgos:
Vía aérea central permeable. Tapones mucosos en los bronquios segmentarios y subsegmentarios basales posterior y lateral del lóbulo inferior izquierdo. Han disminuido significativamente las opacidades de los lóbulos inferiores, especialmente del izquierdo, persiste pequeño foco de condensación - atelectasia subpleural basal posterior y aisladas densidades centrolobulillares pequeñas bilaterales. No se observa derrame pleural. Grandes vasos mediastínicos permeables y de calibre normal. Catéter central periférico derecho con extremo distal en vena cava superior. Corazón de tamaño normal, no se observa derrame pericárdico. No se observaron adenopatías. Sin lesiones óseas de carácter agresivo.

Impresión:
Disminución de las opacidades de los lóbulos inferiores.